Tomografía computada de tórax

ANTECEDENTES CLINICOS: Síndrome febril. Obs. TEP. El tronco de la arteria pulmonar mide 26 mm y presenta adecuado contraste al igual que sus ramas. No se identifican defectos de llene sugerentes de trombo. Corazón de tamaño normal, sin signos de sobrecarga de cavidades derechas. No se observan focos de condensación ni derrame pleural. No se observan adenopatías mediastínicas. Árbol traqueo bronquial principal permeable. Aorta de calibre normal

Impresión diagnóstica:
Examen negativo para tromboembolismo pulmonar.